TC de tórax

Hallazgos:
Reemplazo aórtico ascendente que se extiende desde la porción sino-tubular hasta el istmo. A ese nivel se observa un alambre de cerclaje intraaórtico. Flap de disección aórtico que se extiende inmediatamente distal a la arteria subclavia izquierda hasta la bifurcación ilíaca, con extensión en un corto tramo de la arteria ilíaca común derecha. El lumen falso presenta flujo de reentrada a nivel de la arteria renal derecha. Secuencia convencional de origen de los troncos supraaórticos, como variante de la vertebral izquierda nace forma independiente entre la carótida común y la supra e izquierdas. En segmento en valorable de los troncos supraaórticos son permeables, y no presentan disección. La arteria vertebral izquierda, tronco celíaco, mesentérica superior y renales emergen del lumen verdadero. Trombosis parcial del lumen falso proximal al tronco celíaco. Calcificación de la pared del lumen falso de aorta descendente y aorta abdominal proximal al tronco celíaco. El flap de disección se extiende a la arteria ilíaca derecha, que presenta dilatación del segmento ilíaco común, alcanzando 23,8 mm. Ambas ilíacas externas permeables de calibre normal. Alambres de cerclaje de esternotomía contínuos, con avanzados signos de consolidación ósea. Clips quirúrgicos proyectados en región axilar derecha. Medidas de la aorta: Anillo valvular aórtico : 27 mm. Porción sinusal : 40 mm. Unión sino-tubular : 29 mm. Aorta ascendente proximal : 41 mm. Aorta ascendente distal : 36 mm. Arco aórtico transverso : 48 mm. Arco aórtico distal : 52 mm. Istmo : 56 mm. Aorta descendente : 59 mm (lumen falso 46 mm). Aorta infradiafragmática : 53 mm (lumen falso 41 mm). Aorta a la altura del tronco celíaco : 49 mm (lumen falso 38 mm). Aorta a la altura de la arteria mesentérica superior : 51 mm (lumen falso 38 mm). Aorta a la altura de las arterias renales : 42 mm (lumen falso 35 mm). Aorta infrarrenal : 40 mm (lumen falso 30 mm). Tronco de la arteria pulmonar de 35 mm de diámetro. Corazón de tamaño normal. Linfonodos mediastínicos de tamaño normal. Superficies pleurales y pericardio sin alteraciones. Árbol traqueo-bronquial principal permeable. Pulmones sin imágenes de condensación ni nódulos sospechosos. Esqueleto torácico sin lesiones.

Impresión diagnóstica:
Disección aórtica tipo B de Stanford hasta el tercio proximal de la arteria ilíaca común derecha. Lumen falso permeable con áreas de trombosis parcial. Cambios postquirúrgicos en aorta ascendente. Dilatación del tronco de la arteria pulmonar. Aneurisma de aorta descendente y abdominal, con diámetro máximo de 59 mm en la aorta descendente torácica.